TC de tórax

Hallazgos:
Tráquea y bronquios principales permeables. Granuloma calcificado en el lóbulo superior izquierdo. No se observan otras imágenes nodulares pulmonares. Pequeño acumulo de tejido adiposo en el plano de la cisura pleural mayor a derecha. No se observa derrame pleural. Grandes vasos de configuración y calibre normal. Placas ateromatosas calcificadas en aorta y arterias coronarias. Corazón de tamaño conservado. Linfonodos hiliares y mediastínicos de tamaño normal.

Impresión:
Sin evidencias de extensión intratorácica de su enfermedad de base.